Tomografía computada de tórax

Hallazgos:
Enfisema pulmonar sin cambios. En el lóbulo medio persiste nódulo de 7 mm. y una opacidad nodular periférica que no presentan cambios al comparar con estudio anterior de Abril. No se observa derrame pleural. Grandes vasos mediastínicos y corazón sin variaciones. Linfonodos hiliares de tamaño normal. Persiste un linfonodo periesofágico aumentado de tamaño, sin variaciones.

Impresión:
Enfisema pulmonar. Nódulos pulmonares estables. Linfonodo periesofágico aumentado de tamaño, sin cambios.